Hallazgos: Árbol traqueo bronquial principal permeable. Engrosamiento de pared de bronquios principales y segmentarios. Extensas opacidades en vidrio esmerilado, bilaterales, parchadas. Algunas áreas asociadas a engrosamiento intra e interlobulillar con bronquiolectasias y otras a pequeños focos de condensación de predominio periférico. La distribución en el plano axial y craneocaudal no presenta predominio. Dos imágenes nodulares con aspecto de impactación mucosa bronquial en el segmento superior del LID (Imagen 114 y 121). No se observa derrame pleural. Pericardio fino. Corazón de tamaño normal Grandes vasos mediastínicos son de trayecto normal. El tronco de la arteria pulmonar mide 29 mm. Placas calcificadas en arco aórtico, aorta descendente y vasos supraorticos. Dos linfonodos mediastínicos paratraqueales derechos calcificados y uno hiliar derecho. No se observan lesiones oseas infiltrativas
Impresión diagnóstica: Enfermedad pulmonar multifocal con predominio de vidrio esmerilado y algunos elementos de organización (reticulo con bronquiolectasias por tracción). El espectro de posibilidades es amplio. En primer lugar considerar proceso inflamatorio/infeccioso. Se sugiere controlar Ateromatosis aortica y de vasos supraorticos.